HALLAZGOS:
Árbol tráqueo-bronquial principal de calibre conservado.. La arquitectura pulmonar se encuentra distorsionada por opacidades reticulares y bronquiectasias por tracción, de localización preferentemente subpleural y con predominio en las bases, donde se asocian a áreas de vidrio esmerilado. Derrame pleural laminar a izquierda. No se observa neumotórax. Linfonodos paratraqueales inferiores aumentados de tamaño, de hasta 11 mm. Grandes vasos mediastínicos de trayecto y calibre normal. Placas de ateroma de la pared aórtica, algunas calcificadas. Corazón de tamaño normal, sin derrame pericárdico.

IMPRESIÓN DIAGNÓSTICA:
Enfermedad pulmonar difusa fibrosa con patrón de posible UIP. Adenopatías mediastínicas. Derrame pleural laminar a izquierda. Ateromatosis aórtica.